Hallazgos: Árbol traqueo-bronquial principal permeable. No se observan imágenes de condensación ni nódulos mayores de 6 mm. Superficies pleurales y pericardio sin alteraciones. Corazón de tamaño normal. Grandes vasos mediastínicos de trayecto y calibre normales. No se observan linfonodos mediastínicos aumentados de tamaño. El estudio ventana ósea no muestra rasgos de fractura.
Impresión diagnóstica: Estudio sin evidencia de lesión ósea traumática aguda actual.